Informe de TC de tórax

Hallazgos:
Traquea y bronquios principales permeables, de calibre conservado. Pulmones adecuadamente insuflados. No se observan focos de condensación. Dos nódulos sólidos de 3 mm en ambos lóbulos inferiores . Vasos mediastínicos de calibre y trayecto normales. Corazón de tamaño normal. No se observa derrame pleural ni pericardico. No se observan linfonodos mediastínicos, hiliares ni parietales aumentados de tamaño. Estructura ósea sin hallazgos significativos.

Impresión diagnóstica:
Pequeños nódulos pulmonares de naturaleza indeterminada.